Descripción de hallazgos: Tráquea y bronquios principales permeables. Parénquima pulmonar moderadamente insuflado, nódulo de 4 mm en lóbulo superior izquierdo (imagen 37). Estructuras vasculares mediastínicas, corazón de tamaño normales. No observo adenopatías. No hay derrame pleural ni pericárdico. No observo lesiones óseas de tipo destructivas.
Impresión diagnóstica: Nódulo pulmonar de aspecto indeterminado.